Tomografía computada de tórax

Descripción de hallazgos:
Aorta torácica elongada, de calibre y trayecto conservados, con extensa ateromatosis, con mayor compromiso de su porción descendente, con algunas placas complejas. Compromiso ateromatoso calcificado que se extiende al origen de los troncos supraaorticos, lo que son de trayecto y calibre normal, y a las principales ramas coronarias. Las medidas de la aorta son: Segmento Medida (mm) Anillo valvular aórtico 26 x 24 mm Porción sinusal 38 mm Unión sino-tubular 27 mm Aorta ascendente 33 mm Arco aórtico 32 mm Istmo 31 mm Aorta descendente 30 mm Tronco de la arteria pulmonar de 25 mm de diámetro. Corazón de tamaño normal. No se observa derrame pericardico. Linfonodos paratraqueales bilaterales, paraaorticos, subaorticos y subcarinales, estos últimos de hasta 11 mm. Pequeña hernia hiatal por deslizamiento. Árbol traqueo-bronquial principal permeable. Opacidades reticulares intralobulillares periféricas, de predominio bibasal, asociado a la presencia de bronquiectasias y bronquielectasias por tracción, discretas opacidades en vidrio esmerilado, y algunos fenómenos de panalización. Leve enfisema paraseptal bilateral de predominio superior. No se observan imágenes de condensación ni nódulos de aspecto sospechoso. No se observa derrame pleural. Esqueleto torácico sin lesiones destructivas. Cambios degenerativos multisegmentarios de la columna dorsal.

Impresión diagnóstica:
Extensa ateromatosis aortocoronaria y del origen de los troncos supraaorticos, con algunas placas complejas asociadas. Enfermedad intersticial pulmonar difusa fibrótica, con patrón consistente con UIP. Leve enfisema pulmonar paraseptal. Pequeña hernia hiatal por deslizamiento.